TC DE TÓRAX

HALLAZGOS:
Árbol tráqueo-bronquial principal permeable. Grandes vasos mediastínicos de trayecto y calibre normal. Placa ateromatosa calcificada en el origen de la arteria subclavia izquierda y aorta. Pulmones bien insuflados. Opacidades reticulares de predominio periférico en el tercio superior del ambos campos pulmonares No se observa derrame pleural. Masa sólida paratraqueal izquierda de 23 x 32mm. de estructura heterogénea con uso de contraste que contacta ampliamente y desvía la traquea al lado contralateral. Corazón de tamaño normal. Dilatación del tercio superior del esófago secundario a engrosamiento parietal concéntrico de aspecto neoplásico. Dilatación de la vía biliar intra y extrahepática sin un factor obstructivo evidente. Aerobilia.

IMPRESIÓN:
Engrosamiento parietal concéntrico del tercio superior del esófago de aspecto neoplásico. Se sugiere evaluar dirigidamente. Masa paratraqueal izquierda que podría corresponder a una adenopatía metastásica. Opacidades reticulares en el tercio superior de ambos campos pulmonares. Ateromatosis cálcica de la aorta y arteria subclavia izquierda. Dilatación de la vía biliar intra y extrahepática sin un factor obstructivo evidente. Aerobilia.